Hallazgos: Árbol traqueo-bronquial principal permeable. No se observa imágenes de condensación. Pequeños nódulos pulmonares calcificados benignos. Superficies pleurales y pericardio sin alteraciones. Corazón de tamaño normal. Vena yugular interna derecha pequeña, posiblemente secuela de trombosis. Restantes vasos mediastínicos de trayecto calibre normales. Ateromatosis aórtica. No se observa linfonodos mediastínicos aumentado de tamaño. Esqueleto torácico sin lesiones traumáticas ni destructivas. Catéter con reservorio con extremo distal en aurícula derecha.
Impresión diagnóstica: Examen sin evidencias de diseminación torácica. Ateromatosis aórtica.